TC de tórax
Hallazgos: Tráquea y bronquios centrales permeables. Leve engrosamiento de septos interlobulillares compatible con edema pulmonar. Nódulo pulmonar del lóbulo superior derecho, segmento apical de 8 mm. Nódulo de 3 mm en base lateral del lóbulo inferior derecho. Nódulo de 3 mm subpleural del segmento medial del lóbulo medio. Bandas atelectásicas en ambas bases pulmonares. Derrame pleural bilateral de escasa cuantía, mínimo derrame pericardio. Corazón de tamaño normal. No observo adenopatías.
Impresión diagnóstica: Nódulos pulmonares, el de mayor tamaño en el lóbulo superior derecho. Signos de edema intersticial. Mínimo derrame bilateral. Atelectasias bibasales.